Hallazgos: Se logra adecuado contraste a nivel de aorta descendente. Aorta ascendente de morfología y calibre normal. Inmediatamente distal a la emergencia del tronco braquiocefálico derecho se observa endoprótesis que se extiende hacia distal por aorta descendente hasta la altura de la bifurcación de la arteria pulmonar. El lúmen de la endoprotesis está permeable, mide 27 mm, sin signos de trombosis, sin desplazamiento al comparar con examen previo Inmediatamente distal a endoprótesis existe una comunicación con el lumen falso. Existe trombosis del lumen falso proximal y distal a esta comunicación. Aorta ascendente: 31 mm. Máximo diámetro aórtico 48 mm. Aorta supradiafragmáica 40 mm. Aorta infradiafragmática: 40 mm Aorta infrarrenal: 30 mm Además proximal a la salida de la arteria mesentérica superior existe pequeña comunicación del lumen verdadero con el lumen falso. El tronco celíaco, arteria mesentérica superior, arteria renal derecha nacen del lumen verdadero sin signos de estenosis. Se encuentran permeables. La arteria renal izquierda nace del lumen falso con flujo evidentemente más lento hacia ese riñón. El flap de disección se extiende por arteria ilíaca izquierda justo superior a la bifurcación de esta. No se observan signos de rotura actual. No se observa derrame pleural. No se observan linfonodos mayores de 10 mm. Ha desaparecido hematoma subcapsular hepatico. Atelectasia de segmento posterior y lateral del lóbulo inferior izquierdo. Pequeña hernia diafragmática con contenido de grasa del epiplón de aproximadamente 2.5 x 1.5 cm.
Impresión: Disección aórtica tipo B operada con diámetro máximo de 48 mm Endoprótesis de aorta descendente sin signos de complicación.